Tomografía computada de tórax

Hallazgos:
Aorta torácica permeable en todos sus segmentos. No se observa flap de disección, hematoma intramural ni cambios inflamatorios perivasculares. No se observa placas ateromatosas de importancia en la aorta ascendente tubular. Algunas placas de ateroma calcificadas y no calcificadas en el arco y aorta descendente. Orígenes de los troncos supraaórticos, tronco celíaco, arteria mesentérica superior y arterias renales permeables, con algunas placas ateromatosas no significativas, tronco arterial braquiocefálico derecho elongado. El origen de las arterias coronarias es normal, dominancia derecha. Calcificaciones coronarias. Corazón con dilatación de la aurícula izquierda y aumento de grosor de la pared del VI, la pared septal mide 17 mm y la pared lateral 12 mm. No se observa derrame pericárdico. Extensas calcificaciones en la válvula aórtica, el score de calcio es de 2968,5 UA. Válvula aórtica con tres velos aunque impresiona funcionalmente bicúspide, por fusión de los velos coronarios derecho e izquierdo (Sievert 1). Las medidas de la aorta son las siguientes: plano valvular 31 x 25 mm, región sinusal 35 x 36 x 38 mm, unión sinotubular 33 x 35, aorta ascendente 35 x 36 mm, arco transverso 28 x 30 mm, istmo 26 x 32, aorta supradiafragmática 28 x 26 mm. No se observaron adenopatías ni derrame pleural. Vía aérea principal permeable, engrosamiento difuso de las paredes bronquiales. Dilatación bronquiolar focal en el segmento apical del lóbulo superior derecho. No se observa focos de condensación ni nódulos pulmonares de morfología sospechosa. Tronco arterial pulmonar de calibre normal, permeable, así como sus ramas principales. Sin lesiones óseas de carácter agresivo.

Impresión diagnóstica:
Signos de valvulopatía aórtica, según lo descrito. Dilatación aurícula izquierda e hipertrofia ventricular izquierda. Ateromatosis aortocoronaria.